TC de tórax
Descripción de hallazgos: Se obtuvo contraste adecuado de la arteria pulmonar y sus ramas hasta nivel segmentario. No se observa defectos de llene sugerentes de trombo. Tronco de la arteria pulmonar de calibre normal. Cámaras cardíacas de tamaño normal. Relación VD/VI menor a 1. Enfisema pulmonar. Derrame pleural laminar a derecha. Pequeño foco de condensación periférico en el segmento basal posterior del LID. Árbol tráqueo-bronquial principal permeable. Adenopatías subcarinales, la mayor de aproximadamente 2 cm en el eje menor. Adenopatía paratraqueal superior derecha, de 11 mm
Impresión: Examen negativo para tromboembolismo pulmonar. Foco de condensación del lobulo inferior derecho asociado a derrame pleural laminar.